TC de tórax

Hallazgos:
Examen técnicamente adecuado, con buena opacificación de la arteria pulmonar y sus ramas. No se observan defectos de llenado en el árbol arterial pulmonar compatibles con trombos. Tronco de la arteria pulmonar de 28 mm de diámetro, como variante anatómica presenta una leve dilatación focal de su extremo distal. Cámaras cardiacas de tamaño conservado, con relación VD/VI < 1. No se observa derrame pericárdico. Grandes vasos mediastínicos sin alteraciones. No se observan linfonodos mediastínicos aumentados de tamaño. Superficies pleurales sin alteraciones. Árbol traqueo-bronquial principal permeable. Pulmones adecuadamente insuflados, sin imágenes de condensación ni opacidades en vidrio esmerilado. Esqueleto torácico sin lesiones agresivas. Suturas de esternotomía, la más distal en cartílago. Pequeño nódulo tiroideo hipodenso derecho. La imagen de abdomen superior muestra escaso neumoperitoneo.

Impresión:
Examen sin evidencias de tromboembolismo pulmonar ni neumonía actual. Leve neumoperitoneo, esperable en contexto postquirúrgico.